Informe de TC de tórax
Hallazgos: El tronco de la arteria pulmonar presenta calibre 28 mm de diámetro inmediatamente previo a la bifurcación. No se observan defectos de llene a nivel del tronco de arteria pulmonar, sus ramas principales, lobares y segmentarias. El corazón un aumento global de tamaño. Electrodos en orejuela y ventrículo derecho. Aorta de trayecto y calibre conservado con algunas placas de ateroma cálcico. Adenopatia paratraqueal inferior derecha aumentada de tamaño, mide 16 mm. No se observa derrame pleural.
Impresión: Examen negativo para TEP. Adenopatía mediastínica. Cardiomegalia.